TOMOGRAFÍA COMPUTADA DE TÓRAX
HALLAZGOS: Arbol traque-bronquial principal permeable. Pulmones sin imágenes de condensación. Nódulo sólido de 3 mm en el segmento anterior del lóbulo superior izquierdo de aspecto indeterminado (imagen 56) Se observan linfonodos mediastínicos aumentados de tamaño. Corazón de tamaño normal. Pericardio sin alteraciones. Grandes vasos mediastínicos y calibre normales. No se observa derrame pleural. Esqueleto torácico normal.
IMPRESIÓN DIAGNÓSTICA: Pequeño nódulo en el lóbulo superior izquierdo de naturaleza indeterminada.